TC de tórax
Hallazgos: Arbol tráqueo bronquial permeable. No se identifican focos de condensación. Imágenes con densidad cálcica de 2 y 3 mm. en el segmento apical del LSD, compatibles con nódulos calcificados. Pleural y pericardio sin alteraciones. Corazón de tamaño conservado. Grandes vasos mediastínicos de trayecto y calibre conservados, el tronco de la arteria pulmonar mide 21 mm, la aorta ascendente mide 34 mm. Placas ateromatosas a nivel del cayado aórtico y vasos supraaórticos, algunas de ellas calcificadas. No se observan linfonodos mayores a 10 mm. Linfonodo cervical izquierdo levemente aumentado de tamaño, mide 7 mm en el eje menor. No se observan lesiones óseas destructivas en el siguiente estudio.
Impresión diagnóstica: Linfonodo cervical izquierdo levemente aumentado de tamaño, inespecífico.